TOMOGRAFÍA COMPUTADA DE TÓRAX
HALLAZGOS: Árbol tráqueo-bronquial principal permeable. Grandes vasos mediastínicos de trayecto y calibre normal. Tronco de arteria pulmonar mide 28mm. Aorta ascendente 35mm. Aorta torácica descendente 23 mm. Aterosclerosis aórtica. Pulmones bien insuflados, sin imágenes de condensación. No se observan nódulos mayores de 3 mm. No se observa derrame pleural ni neumotórax. No se observa linfonodos mediastínicos aumentados de tamaño. Corazón de tamaño normal. Pequeñas calcificaciones valvulares aórticas.
IMPRESIÓN: Aterosclerosis aórtica. Valvulopatía aórtica.